Tomografía computada de tórax
Hallazgos: Árbol traqueo-bronquial principal permeable. Pulmones adecuadamente insuflados, sin imágenes de condensación ni nódulos sospechosos. Leve enfisema paraseptal. Tenues densidades micronodulares poco definidas de predominio periférico en los lóbulos superiores, posiblemente en relación con hábito tabáquico. No se observa derrame pleural. Corazón de tamaño normal. Pericardio sin alteraciones. Grandes vasos mediastínicos de trayecto y calibre normales. Nódulo sólido mediastínico anterior prevascular de 13 mm, de baja densidad (promedio 35 UH), bien delimitado, contacta la superficie pericárdica, con aparente fino plano de clivaje adiposo entre ambas estructuras. No se observan otros nódulos ni adenopatías mediastínicas. Esqueleto torácico sin lesiones destructivas. Algunos lesiones osteoblásticas en arcos costales, posiblemente focos de enostosis.
Impresión: Nódulo mediastínico anterior, que puede corresponder a timoma o a adenopatía. Leve enfisema pulmonar.